Hallazgos: Árbol traqueo bronquial principal permeable. No se observan focos de condensación. Tenue opacidad nodular de 2 mm en el segmento anterior del lóbulo superior izquierdo, sin variaciones. No se observa nódulos mayores de 3 mm. No se observa derrame pleural ni neumotórax. Grandes vasos mediastínicos de calibre y trayecto conservado. Placas ateromatosas calcificadas aorto-coronarias y de vasos supraaórticos, algunas de aspecto vulnerable. Corazón de tamaño normal. Linfonodos mediastínicos de tamaño normal. Catéter de quimioterapia subcutáneo izquierdo, con extremo distal en vena cava superior. Esqueleto óseo sin lesiones destructivas.
Impresión diagnóstica: Examen sin cambios respecto a estudio previo.